TC de tórax

Hallazgos:
Traquea y bronquios permeables. Parénquima pulmonar de estructura normal, sin focos de condensación. Granuloma calcificado en el pulmón derecho. Pequeño nódulo de 2 -3 mm en el lóbulo superior derecho. No se observan focos de condensación, superficies pleurales normales. Grandes vasos del mediastino de trayecto y calibre conservado. Placas de calcio en la pared aórtica. Corazón de tamaño normal. Leve cantidad de líquido pericárdico. Linfonodos mediastínicos e hiliares de tamaño normal. En el cuerpo vertebral de T7 se observa una lesión lítica con imagen de partes blandas que se extiende al canal raquídeo. Cálculo renal izquierdo de 6 mm.

Impresión:
Pequeño nódulo pulmonar superior derecho de naturaleza indeterminada. Lesión lítica de T7 con imagen de partes blandas asociado, sospechoso de un implante secundario.